HALLAZGOS: Traquea y bronquios principales permeables, con leve engrosamiento y algunos fenómenos de impactación mucosa en la vía periférica en los lóbulos inferiores. opacidades en vidrio esmerilado bilaterales asociadas a imágenes quísticas de pared bien definida distribuidas en parche por todo el parénquima, mayor a derecha, de distintos tamaños, algunas formando conglomerados de hasta 34 mm en el LSD. Discreto engrosamiento septal pulmonar derecho. Nódulos centrolubulillares pulmonares derechos, algunos con morfología de árbol en brote en lóbulo medio e inferior derecho. No se observa focos de condensación, derrame pleural ni neumotórax. Linfonodos paratraqueales derechos superiores e inferiores de hasta 10 mm. Grandes vasos mediastínicos de trayecto y calibre normal. Corazón de tamaño normal.
IMPRESIÓN: Opacidades en vidrio esmerilado bilaterales asociadas a imágenes quísticas (neumatoceles), de aspecto inflamatorio - infeccioso. Considerar como primera posibilidad etiológica germen oportunista (p. jiroveci). Signos de bronquiolitis infecciosa en lóbulo medio y lóbulo inferior derecho. No es posible descartar infección sobreagregada.